Hallazgos:
Árbol tráqueo-bronquial principal permeable. Grandes vasos mediastínicos de trayecto y calibre normal. Tronco de arteria pulmonar de calibre normal, mide 23mm. Pulmones bien insuflados, sin imágenes de condensación. Nódulo de 4mm en el segmento basal lateral del LII. No se observa derrame pleural. No se observa linfonodos mediastínicos aumentados de tamaño. Corazón de tamaño normal. No se observa derrame pericárdico.

Impresión:
Nódulo de 4 mm en el segmento basal lateral del LII.